DESCRIPCIÓN DE HALLAZGOS:
Tubo endotraqueal con su extremo distal a 5 cm de la carina. Derrame pleural laminar bilateral. Focos de condensación en ambos lóbulos inferiores. Línea venosa en vena cava superior. Sonda nasogástrica y sonda enteral avanzadas hasta estómago. Estructuras vasculares mediastínicas sin alteraciones. No se observa linfonodos mediastínicos aumentados de tamaño.